Informe de TC de tórax
Hallazgos: Se logra adecuado contraste a nivel de arteria pulmonar y ramas segmentarias. No se observan defectos de llene sugerentes de trombos. Arteria pulmonar de calibre normal. Cámaras cardiacas de tamaño normal, sin desviación de septo y con relación VD/VI menor a 1. Árbol tráqueo-bronquial principal permeable. Grandes vasos mediastínicos de trayecto y calibre normal. Extenso enfisema centrolobulillar y paraseptal de predominio en lóbulos superiores. Opacidades en vidrio esmerilado bilateral, perihiliar y simétrico, asociado a algunas áreas de rellene alveolar bilateral. No se observa engrosamiento intersticial ni derrame pleural. Fenómenos hipoventilatorios en ambas bases pulmonares. No se observa linfonodos mediastínicos aumentados de tamaño. Existe un linfonodo preaortico aparentemente calcificado. Incidentalmente se aprecia un nódulo tiroideo derecho, se sugiere estudio ecográfico diferido.
Impresión: Examen sin evidencia de tromboembolismo pulmonar. Los hallazgos pulmonares descritos son sugerentes de una etiología inflamatoria-infecciosa, considerar en el diagnostico una neumonía viral o por germen oportunista. Enfisema centrolobulillar y paraseptal.